TOMOGRAFÍA COMPUTADA DE TÓRAX

DESCRIPCIÓN DE HALLAZGOS:
Árbol traqueo-bronquial principal permeable. No se observan imágenes de condensación ni nódulos sospechosos. Opacidad nodular de 5 mm en segmento superior de lóbulo inferior derecho, poligonal y adosado a la cisura, con las características de un linfonodo intrapulmonar, sin cambios. En relación al espacio extrapleural adyacente a los arcos posteriores entre la tercera y cuarta costilla derecha se observa una lesión nodular sólida, de morfología fusiforme, bordes bien definidos y densidad adiposa macroscópica (-114 UH), que mide 22 x 15 x 21 mm en sus ejes mayores, de aspecto no agresivo. Superficies pleurales y pericardio sin alteraciones. No identifico lesiones nodulares ni adenopatías en mediastino. Corazón de tamaño normal. Dilatación del tronco de la arteria pulmonar, que mide 32 mm, sin variaciones significativas (AP/ Ao menor de 1). El resto de los grandes vasos mediastínicos permeables y de calibre conservado. Fina calcificación parietal en región sinusal aórtica. No se observan linfonodos mediastínicos aumentados de tamaño. Esqueleto torácico sin lesiones traumáticas ni infiltrativas evidente. Leves cambios degenerativos en columna dorsal.

IMPRESIÓN:
Lesión de estirpe lipomatosa de la pared torácica derecha, de aspecto no agresivo, sin cambios. Dilatación del tronco de la arteria pulmonar. Mínima ateromatosis de la raíz aórtica.